TC DE TÓRAX

HALLAZGOS:
Árbol traqueo-bronquial principal permeable. No se observa focos de condensación ni nódulos. Superficies pleurales y pericárdica sin alteraciones. Corazón de tamaño normal. Grandes vasos mediastínicos de calibre y trayecto normal. No han aparecido linfonodos mediastínicos mayores a 10 mm. Nódulo tiroideo izquierdo hipodenso 14 mm, sin cambios. Cambios postquirúrgicos en T11, sin variación. No han aparecido lesiones óseas de aspecto agresivo.

IMPRESIÓN:
Examen sin evidencia de diseminación en el tórax de primario conocido. Nódulo tiroideo izquierdo, sin cambios.